TC de tórax

Hallazgos:
Se obtuvo buena representación del tronco y las ramas de la arteria pulmonar. No se observan defectos de llenado sugerentes de trombos. Calibre del tronco de la arteria pulmonar alcanza 27 mm. Corazón de tamaño normal. La relación entre el diámetro del ventrículo derecho y el ventrículo izquierdo es menor a 1. No se observa derrame pericárdico ni pleural. Pulmones adecuadamente insuflados, sin focos de condensacion. Fibrosis cortical anterior en la lingula. El calibre de las arterias bronquiales se encuentra dentro de lo normal. No se observan linfonodos mediastinicos, hiliares ni parietales aumentados de tamaño. Estructura ósea sin hallazgos relevantes.

Impresión diagnóstica:
Examen negativo para tromboembolismo pulmonar.